INFORME DE TC DE TÓRAX
HALLAZGOS: Tráquea y bronquios principales de calibre conservado y permeables. Tronco de la arteria pulmonar, aorta y vasos supraaórticos de calibre conservado. Placas de ateromatosis cálcica en arco aórtico y arterias coronarias. Corazón aumentado de tamaño a expensas de las aurículas. Disminución del diámetro anteroposterior del tórax compatible con pectum excavatum. Parénquima pulmonar de adecuada densidad. Leve enfisema pulmonar de predominio centrolobulillar. Nódulo de 3 mm subpleural en el lóbulo superior derecho sin cambios. Otro nódulo de 3 mm en el segmento lateral del lóbulo medio también sin variación. Nódulo calcificado de 5 mm en segmento basal posterior del lóbulo inferior derecho. Pequeña cantidad de enfisema paraseptal y centrolobulillar. No se observan condensaciones. No se observa derrame pleural. No se observa la imagen quistica pericárdica en este examen. Ausencia parcial músculos pectoral mayor y menor izquierdo que se observan sólo en la región superior. Fusión de primera y segunda costilla derecha.
IMPRESIÓN: Nódulos pulmonares de naturaleza indeterminada sin cambios al comparar con examen previo. Nódulo calcificado de aspecto benigno en el lóbulo inferior derecho. Leve enfisema pulmonar. Ateromatosis aórtica y arterias coronarias. Pectum excavatum. Síndrome de Poland.